Informe de TC de tórax

Antecedentes clínicos:
Inmunosupresión. Sarcoma de Kaposi.

Descripción de hallazgos:
Tráquea y bronquios permeables. Extenso engrosamiento de septos interlobulillares bilateral, algo más destacado en el lóbulo inferior derecho en las bases pulmonares y lóbulo superior izquierdo, asociado a numerosos nódulos bilaterales pulmonar de hasta 8mm. También se observan imágenes nodulares parcialmente definidas rodeadas de atenuación en vidrio esmerilado bilaterales, la mayor de ellas de 8 mm en el lóbulo inferior derecho (imagen 165). Pequeño foco de condensación basal posterior izquierdo. Leve derrame pleural izquierdo y marginal derecho. Aorta torácica y arteria pulmonar de calibre conservado. Corazón de tamaño normal. Leve aumento de tamaño de linfonodos mediastínicos e hiliares. Adenopatías axilares bilaterales de hasta 31 mm. Estructura ósea sin lesiones destructivas o infiltrativas.

Impresión:
Extenso compromiso intersticial bilateral de aspecto neoplásico secundario. Nódulos pulmonares bilaterales, concordantes con antecedente de sarcoma de Kaposi. Leve derrame pleural bilateral. Adenopatías axilares bilaterales. Linfonodos mediastínicos e hiliares levemente aumentados de tamaño.